INFORME DE TC DE TÓRAX

DESCRIPCIÓN DE HALLAZGOS:
Tráquea y bronquios principales permeables. Signos de lobectomía inferior izquierda. Tenue patrón en mosaico en el pulmón izquierdo. Bronquiolectasias asociadas a imágenes de impactación mucosa y algunos nódulos centrolobulillares en la región lateral inferior del pulmón izquierdo. Opacidades nodulares de 4 y 3 mm (imágenes 66 y 59) en la región apical del pulmón izquierdo que impresionan corresponder a impactaciones mucosas. Atelectasia de la región posterior y basal del pulmón izquierdo. Mínimo derrame pleural izquierdo. Imágenes hiperdensas en la superficie pleural basal izquierda. El hemidiafragma izquierdo impresiona discontinuo y no se reconoce un claro plano de clivaje adiposo entre el fondo gástrico y la región basal del pulmón. No se observa derrame pericárdico. Silueta cardíaca de tamaño normal. Grandes vasos mediastínicos de trayecto y calibre normales. Placas de ateroma calcificadas aórticas. No se identifica linfonodos mediastínicos mayores a 10 mm de diámetro. No se observa lesiones óseas traumáticas ni infiltrativas. Nódulos tiroideos bilaterales y en el istmo, éste último mide hasta 12 mm y corresponde al de mayor tamaños, algunos de ellos con calcificaciones. Nódulo sólido suprarrenal izquierdo de 9 mm. Pequeño quiste renal derecho.

IMPRESIÓN:
Cambios post quirúrgicos de lobectomia inferior izquierda y pleurodiafragmáticos izquierdos. Algunos signos de la vía aérea pequeña. Mínimo derrame pleural izquierdo. Nódulos tiroideos bilaterales. Nódulo suprarrenal izquierdo.